Hallazgos: Tráquea y bronquios principales permeables, de calibre normal. Parénquima pulmonar de estructura normal, sin focos de condensación ni nódulos sospechosos. No se observa derrame pleural. Grandes vasos de trayecto normal. La aorta ascendente mide 23 mm y la descendente 19 mm. El tronco de la arteria pulmonar mide 24 mm. Corazón de tamaño normal. Pericardio sin alteraciones. Linfonodos mediastínicos, hiliares y parietales normales. En el sexto arco costal lateral derecho hay una tenue area esclerotica mal delimitada, que en concordancia con cintigrafia reciente impresiona corresponder a implante. Se observa masa retroperitoneal en cortes abdominales.
Impresión: Sin evidencia de diseminación intratoracica, lesión ósea costal sugerente de implante. Masa retroperitoneal.